Descripción de hallazgos: Examen limitado por artefacto de movimiento respiratorio, especialmente hacia las bases. Vía aérea principal permeable. No se observa zona de estenosis en la tráquea. Engrosamiento de las paredes bronquiales, especialmente en los lóbulos superiores y leve dilatación bronquial proximal en el lóbulo superior derecho. No se observa focos de condensación ni nódulos de morfología sospechosa. Leve enfisema pulmonar paraseptal. Superficie pleural lisa, sin derrame. Grandes vasos mediastínicos de calibre normal. Corazón de tamaño normal. No se observa derrame pericárdico. Linfonodos hiliares y mediastínicos normales. Esqueleto torácico sin lesiones. Imagen con densidad metálica en el plano adiposo subcutáneo de la región pectoral derecha, inespecífica.
Impresión: Leve enfisema pulmonar.